Tomografía computada de tórax

Hallazgos:
Adecuada opacificación de arterias pulmonares. No se identifican defectos intraluminales sugerentes de tromboembolismo pulmonar. Árbol tráqueo-bronquial principal permeable. Pulmones bien insuflados, sin sombras de condensación ni nódulos. No se observa derrame pleural. No se observa linfonodos mediastínicos aumentados de tamaño. Grandes vasos mediastínicos de trayecto y calibre normal. Tronco de arteria pulmonar con diámetro en valor límite alto, de 29mm. Ateromatosis cálcica aórtica. Corazón de tamaño normal, con adecuada relación entre sus cámaras..

Impresión diagnóstica:
Examen sin hallazgos sugerentes de TEP. Ateromatosis cálcica aórtica.